TC de tórax

Hallazgos:
Árbol tráqueo-bronquial principal permeable. Grandes vasos mediastínicos de trayecto y calibre normal. Pulmones bien insuflados, sin sombras de condensación ni nódulos. Nódulo de 2 mm en segmento basal posterior de LII, sin variaciones Bandas atelectásicas en lóbulo superior e inferior izquierdo y en lóbulo medio presentes en examen previo, sin variaciones. No se observa derrame pleural. Aumento de tamaño de linfonodos paracardiacos, el mayor de ellos de 9 mm (medía 4 mm). Corazón de tamaño normal. Cateter de quimioterapia con extremo en vena cava superior.

Impresión:
Nódulo en lobulo inferior izquierdo de naturaleza indeterminada, sin cambios respecto a examen previo. Adenopatías paracardíacas.